TC de tórax

Descripción de hallazgos:
Tráquea y bronquios principales permeables. No observo nódulos pulmonares sospechosos. Pequeñas imágenes de impactación mucosa bronquial. Corazón y grandes vasos del mediastino de calibre y trayecto normal, no hay adenopatías mediastínicas. No se demostró alteración de la pleura ni en pericardio. No hay lesiones óseas destructivas en el esqueleto torácico.

Impresión:
Sin evidencia de diseminación torácica.